Hallazgos: Árbol traqueo-bronquial principal permeable. Signos de enfermedad pulmonar intersticial con presencia de a reticulado y leve aumento atenuación en vidrio esmerilado, asociado a bronquiectasias y bronquiolectasias por tracción, predominio hacia las bases, con respecto a subpleural. Superficies pleurales y pericardio sin alteraciones. Corazón de tamaño normal. Leve derrame pericárdico. Grandes vasos mediastínicos de trayecto y calibre normales. Tronco de la arteria pulmonar de calibre conservado, mide 25 mm. No se observan linfonodos mediastínicos aumentados de tamaño. Catéter venoso subclavio con extremo distal en vena cava superior. Dilatación esofágica con nivel hidroaereo y sonda enteral en su interior. Aplastamiento de la plataforma superior de T7.
Impresión: Signos de enfermedad pulmonar intersticial, con patrón de NSIP variedad fibrosa. Leve derrame pericardico. Dilatación esofágica. Fractura del cuerpo vertebral de T7.